INFORME DE TC DE TÓRAX
HALLAZGOS: Arbol traqueobronquial principal permeable. Derrame pleural de moderada cuantía bilateral. Pulmones hipoinsuflados. Focos de condensación en ambos lóbulos inferiores. También se observa pequeño foco de condensación en el lóbulo medio. Cámaras cardíacas de tamaño dentro de rangos normales. No se observa derrame pericárdico. No se observa linfonodos mediastínicos aumentados de tamaño.